Tomografía computada de tórax

Descripción de hallazgos:
En el territorio vascular pulmonar no se observan defectos de llene que sugieran tromboembolismo. El tronco de la arteria pulmonar principal mide 29 mm. Corazón de tamaño normal. La relación ventrículo derecho - ventrículo izquierdo es menor de 1. arterioesclerosis aórtica y coronaria. Linfonodos mediastínicos levemente aumentados de tamaño de hasta 12 mm de diámetro. Discreta cantidad de líquido pericárdico. Traquea y bronquios permeables. En el parénquima se observa aumento de densidad en vidrio esmerilado, en ambos pulmones, mayor en las regiones superiores y particularmente en el LSI, asociado a engrosamiento intralobulillar. Enfisema centro lobulillar mayor en los lóbulos superiores. Discreto derrame pleural.

Impresión:
Infarto agudo al miocardio. Examen sin evidencias de tromboembolismo pulmonar. Las opacidades en vidrio esmerilado son inespecífica, pueden estar en el contexto de hemorragia, edema pulmonar o proteinosis alveolar entre otras causas. Discreto derrame pleural bilateral. Enfisema pulmonar. Arteriosclerosis aórtica y coronaria.